TC de tórax
Hallazgos: Árbol tráqueo-bronquial principal permeable. Grandes vasos mediastínicos de trayecto y calibre normal. Enfisema centrolobulillar y paraseptal, que predomina en los lobulos superiores. Se identifican algunas bulas apicales derechas. En el segmento posterior del lobulo superior derecho, a nivel de la cisura, se identifica una masa de bordes espiculados, de 3 cms de diámetro que amputa un bronquio subsegmentario. Aumento de grosor de la pared del bronquio segmentario posterior y pared posterior del bronquio intermedio, lobar superior derecho y fuente derecho. Nódulo calcificado de 6 mm, en el segmento superior del lobulo inferior derecho. Nódulo calcificado de 2 mm en el segmento anterior del lobulo superior izquierdo. No se observa derrame pleural. Linfonodo subcarinal y paratraqueales superiores e inferiores bilaterales, menores de 10 mm en el eje menor. Corazón de tamaño normal. Ateromatosis calcica de la aorta Barras de fijación con tornillos transpediculares en columna dorsolumbar. No se observa nódulos en las glándulas SSRR.- Catéter de quimioterapia con su extremo distal en vena cava superior.
Impresión diagnóstica: Masa pulmonar derecha compatible con neoplasia pulmonar primaria. El aumento de grosor de la pared posterior del bronquio intermedio, lobar y bronquio fuente pueden indicar compromiso submucoso. Nódulos pulmonares calcificados, de aspecto benigno. Enfisema pulmonar. Ateromatosis calcica de la aorta